Tomografía computada de tórax
Descripción de hallazgos: Discreto neumotórax apical izquierdo. Condensación subpleural de aspecto atelectásico en la língula y segmento posterior del lóbulo inferior izquierdo. Ascenso gástrico lateralizado a izquierda. Bandas atelectásicas en el pulmón derecho. Escasa cantidad de líquido retroesternal, sin captación significativa de sus contornos, luego del uso de contraste endovenoso. Grandes vasos de configuración y calibre conservado. Corazón de tamaño normal. No se observan linfonodos mediastínicos aumentados de tamaño.